TC de tórax

Hallazgos:
Examen realizado en espiración, lo que dificulta su interpretación. Vía aérea principal permeable. Patrón en mosaico pulmonar bilateral, con menor calibre de vasos en las áreas de menor atenuación. Atelectasia parcial de los lóbulos inferiores y bandas atelectásicas bilaterales. Nódulo sólido de 6 mm en el segmento basal lateral del lóbulo inferior izquierdo (imagen 201). Granuloma calcificado en el lóbulo medio. No se observan focos de condensación. Leve derrame pleural derecho y moderado derrame pleural izquierdo no loculado. En la base derecha se observan leve hiperdensidad que puede corresponder a escaso contenido hemático. Contenido hiperdenso parietal en la aorta en todo su trayecto compatible con hematoma intramural que alcanza hasta la raíz aórtica. El grosor del hematoma de hasta 9 mm. La aorta ascendente mide 35 mm, el cayado 36 mm y la aorta descendente proximal 34 mm El tronco de la arteria pulmonar mide 26 mm. Ateromatosis aórtica. Corazón de tamaño normal. Leve derrame pericárdico hiperdenso, compatible con contenido hemático. Ateromatosis coronaria. No se observan linfonodos mayores de 10 mm. No se identifican lesiones óseas de aspecto agresivo. Fracturas costales bilaterales antiguas y fractura por aplastamiento de la plataforma superior del cuerpo vertebral T12. Tiroides de tamaño normal. Catéter yugular derecho con extremo distal en vena cava superior. Edema del tejido celular subcutáneo de la pared toracoabdominal.

Impresión:
Hematoma intramural aórtico con compromiso de la aorta ascendente (tipo A según la clasificación de Stanford). Hemopericardio. Derrame pleural bilateral mayor a izquierda. Patrón en mosaico pulmonar, puede estar en el contexto de obstrucción de la vía aérea distal. Pequeño nódulo pulmonar en el lóbulo inferior izquierdo inespecífico.